TC de tórax
Hallazgos: Árbol traqueobronquial principal permeable. Nódulos pulmonares bilaterales, el de mayor tamaño mide de 13 mm (imagen 72) en el segmento basal posterior del lóbulo inferior derecho, que no han variado significativamente en número ni tamaño. No se observa focos de condensación. Atelectasias bibasales. Superficies pleurales y pericardio sin alteraciones. Corazón de tamaño normal. Grandes vasos mediastínicos de calibre y trayecto habitual. Ateromatosis cálcica en arco aórtico, aorta descendente y vasos supraaórticos. No se observa linfonodos mediastínicos ni hiliares mayores a 10 mm. Hernia hiatal por deslizamiento. Hernia diafragmática posterior derecha con contenido adiposo, sin signos de complicación. Pequeños nódulos tiroideos sin cambios. Esqueleto torácico sin lesiones traumáticas ni destructivas evidentes. Reservorio de quimioterapia en región pectoral derecha, con extremo distal en aurícula derecha.
Impresión: Nódulos pulmonares bilaterales sin cambios respecto a estudio previo. Ateromatosis aórtica y de vasos supraaórticos.